TOMOGRAFÍA COMPUTADA DE TÓRAX
HALLAZGOS: Árbol tráqueo-bronquial principal permeable. Grandes vasos mediastínicos de trayecto y calibre normal. Escasas placas calcificadas en las paredes aorticas. Catéter de quimioterapia con su extremo distal en vena cava superior. Tiroides aumentada de tamaño a expensas del lóbulo derecho el que se insinua en mediastino superior. Presenta algunos nódulos hipodensos, sin cambios con respecto a examen previo Pulmones bien insuflados, sin imágenes de condensación. Nódulo pulmonar en vidrio esmerilado en el segmento posterior del lóbulo superior derecho, de 4 mm, sin cambios. Opacidad focal alargada subpleural de 6 mm en el segmento superior del lóbulo inferior derecho, sin cambios No se observa derrame pleural. No se observa linfonodos mediastínicos aumentados de tamaño. Corazón de tamaño normal.
IMPRESIÓN: Pequeños nodulos pulmonares estables en tamaño. Bocio.